Descripción de hallazgos:
Arbol traqueobronquial principal permeable, persisten sin cambios las opacidades lineales y en parches distribuidas principalmente en las regiones media y superiores de ambos campos pulmonares que impresionan con finas opacidades reticulares y algunas bronquiectasias y bronquiolectasias por tracción y se asocian a tenues áreas de vidrio esmerilado y enfisema moderado, sin cambios significativos con respecto a estudio previo. No se observan focos de condensación. No se observan nódulos pulmonares sospechosos. Superficies pleurales y pericardio sin alteraciones. Grandes vasos mediastínicos de calibre y trayecto normal. Ateromatosis cálcica aórtica y de vasos supraaórticos. Dilatación aneurismática del tercio proximal de la arteria subclavia izquierda con un trombo excéntrico parcialmente calcificado. No se observan linfonodos mediastínicos aumentados de tamaño. Corazón de tamaño normal. Ateromatosis cálcica de arterias coronarias. Cambios degenerativos de columna dorsal. No se observan lesiones de aspecto agresivo en el esqueleto torácico. Reservorio de quimioterapia en hemitórax anterior derecho con catéter venoso central yugular ipsilateral con extremo distal en vena cava superior.

Impresión diagnóstica:
Control de Ca de colon sin evidencias de diseminación intratorácica en su patología de base. Enfisema pulmonar con elementos de fibrosis, sin cambios significativos con respecto a estudio previo. Ateromatosis cálcica aortocoronaria y de ramas supraaórticas. Dilatación aneurismática de la raíz de la arteria subclavia izquierda.